TC DE TÓRAX

HALLAZGOS:
Tráquea permeable de grosor y calibre conservado. Engrosamiento de las paredes bronquiales y del intersticio axial. Enfisema pulmonar severo, homogéneo de distribución tanto paraseptal como centrolobulillar. En el segmento basal posterior del LID (imagen 201), hay engrosamiento asimétrico de la pared de una bulla, con bordes mal definidos, de hasta 5 mm de espesor. En el segmento lateral del LM un nódulo en vidrio esmerilado periférico aplanado de 11 mm (imagen 155) Superficies pleurales y pericardio sin alteraciones. Corazón de tamaño normal. Ateromatosis aortica calcificada. Grandes vasos mediastínicos de trayecto y calibre normales. Leve ateromatosis aortica calcificada. No se observan linfonodos mediastínicos mayores de 10 mm de diámetro menor. Esqueleto torácico sin lesiones traumáticas ni infiltrativas evidentes. En las imágenes de abdomen superior se observa disminución del tamaño de los riñones.

IMPRESIÓN:
Engrosamiento asimétrico de la pared de una bulla en LID, se sugiere controlar precozmente (6-8 semanas) y de persistir considerar sospechoso de lesión neoplásica. Nódulo en vidrio esmerilado del LM, indeterminado. Enfisema severo, cambios inflamatorios de la vía aérea. Signos de daño renal crónico.